TC de tórax

Hallazgos:
Aorta torácica de calibre y trayecto conservados en todos sus segmentos. Segmento Medida (mm) Anillo valvular aórtico 27 Porción sinusal 38 Unión sino-tubular 30 Aorta ascendente proximal 31 Aorta ascendente distal 33 Arco aórtico transverso 35 Arco aórtico distal 34 Istmo 34 Aorta descendente 30 Aorta a la altura del tronco celíaco 27 Aorta a la altura de la arteria mesentérica superior 25 Aorta a la altura de las arterias renales 23 Aorta infrarrenal 22 Medidas de la aorta: Tronco de la arteria pulmonar de 21 mm de diámetro. Corazón de tamaño normal. Linfonodos mediastínicos de tamaño normal. Superficies pleurales y pericardio sin alteraciones. Árbol traqueo-bronquial principal permeable. No se observa imágenes de condensación ni nódulos. Algunas opacidades reticulares bibasales probablemente de origen hipoventilatorio. Esqueleto torácico sin lesiones traumáticas ni destructivas. Espondilosis dorsal.

Impresión:
Tomografía sin hallazgos de significado patológico.